Hallazgos:
Tráquea y bronquios principales permeables. No se observan imágenes de condensación ni nódulos sospechosos. Grandes vasos mediastínicos de trayecto y calibre normales. Pericardio y superficie pleural sin alteraciones. Corazón de tamaño normal. No se observan adenopatías mediastínicas. Esqueleto torácico sin lesiones infiltrativas ni destructivas. En particular el manubrio esternal se observa bien alineado, no identificando tilt esternal significativo. Discreta prominencia de apéndice xifoides, cual aun no se encuentra calcificado.

Impresión:
Examen sin hallazgos de significado patológico.